Informe de TC de tórax

Hallazgos:
Se obtiene contraste adecuado de arteria pulmonar y sus ramas hasta nivel segmentario. No se identifica defecto de llene sugerente de trombo. El bronquio intermedio y bronquio lobar inferior derecho se observan ocupados por secreciones que se extienden hasta ramas segmentarias. Atelectasia global del lóbulo inferior derecho. Quistes pulmonares bilaterales con contenido aéreo, los que han aumentado discretamente de tamaño con respecto a exámenes previos. Moderada calcificación de paredes aórticas y vasos supraaórticos. No se observa linfonodos mediastínicos aumentados de tamaño. No se observa derrame pleural. Bandas atelectásicas subsegmentarias en el lóbulo izquierdo. Corazón de tamaño normal. Pericardio fino.

Impresión:
Sin evidencia de tromboembolia pulmonar. Atelectasia global del lóbulo inferior izquierdo , con tapón mucoso pudiendo bronquio intermedio lobar inferior. Enfermedad quística pulmonar.